Hallazgos: La imagen de hematoma intramural que comprometía la aorta ascendente en primer examen ya no es visible. Persiste disección aórtica que se origina a nivel del origen de subclavia izquierda, y se extiende hasta iliaca común derecha. Ha aumentado el trombo proximal en el falso lumen, inmediatamente distal a origen de subclavia a izquierda. Ha aparecido un pequeño trombo en el falso lumen en aorta descendente distal. El calibre del arco aortico no ha variado, mide 3 cm previo a la emergencia del tronco arterial braquiocefalico y 2,7 cm previo a la emergencia de la arteria subclavia izquierda. En la aorta descendente se observa aumento significativo del calibre. A nivel del istmo mide 4,6 cm (media 3,5 cm en primer control hace 1 año 3 meses). En el tercio medio mide 4,4 cm (media 3,3 cm) y en el extremo distal mide 3,8 cm (media 3 cm). No se observa signos de hipoperfusión en órganos abdominales. Tronco de arteria pulmonar y sus ramas de calibre normal, permeables, sin defectos de llene sugerentes de trombosis. Arbol traqueobronquial principal permeable. Se observan cuatro nódulos pulmonares menores a 7 mm, dos en segmento basal anterior del lóbulo inferior derecho, uno en segmento basal lateral lóbulo inferior izquierdo y uno en segmento basal posterior lóbulo inferior izquierdo, sin cambios de tamaño con respecto a examenes previos. No se observa derrame pleural ni neumotórax . No se observan adenopatías mediastínicas. Corazón de tamaño normal, sin derrame pericardico.
Impresión: Control de disección aórtica , con aumento de calibre de la aorta descendente y trombosis parcial del falso lumen. Cuatro nódulos pulmonares de aspecto indeterminado, estables en tamaño.